TC de tórax

Descripción de hallazgos:
Examen técnicamente adecuado, con aceptable opacificación de la arteria pulmonar y sus ramas. No se observan defectos de llene en el árbol arterial pulmonar compatibles con trombos. Tronco de la arteria pulmonar de 25 mm de diámetro. Cámaras cardiacas de tamaño conservado, con relación VD/VI < 1. Grandes vasos mediastínicos sin alteraciones. No se observan linfonodos mediastínicos aumentados de tamaño. No se observa derrame pericárdico. Árbol traqueo-bronquial principal permeable. Pulmones adecuadamente insuflados, sin imágenes de condensación ni nódulos sospechosos. No se observa derrame pleural ni neumotórax. Incipientes cambios degenerativos multisegmentarios en columna torácica.

Impresión:
Examen negativo para TEP.